Informe de TC de tórax

Descripción de hallazgos:
Árbol tráqueo bronquial principal permeable. Nódulo de 3 mm en el segmento anterior del lóbulo superior izquierdo (Imagen 101), nódulo poligonal de 4 mm en la cisura menor (Imagen 173). Nódulo de 3 mm en el segmento basal posterior del lóbulo inferior derecho (Imagen 108). Mínimo derrame pleural derecho y laminar izquierdo con tenues atelectasias pasivas. Pericardio sin alteraciones. Corazón de tamaño normal. Grandes vasos mediastínicos de calibre y trayecto habituales. Linfonodos mediastínicos levemente aumentados de tamaño. Esqueleto torácico sin lesiones infiltrativas.

Impresión diagnóstica:
Examen sin hallazgos sugerentes de proceso infeccioso en el tórax Mínimo derrame pleural derecho y laminar izquierdo. Pequeños nódulos pulmonares inespecíficos.